Tomografía computada de tórax

Descripción de hallazgos:
Vía aérea principal permeable. No hay focos de condensación ni nódulos sospechosos. Superficies pleurales lisas. No hay derrame pleural. Corazón de tamaño normal. Grandes vasos del mediastino de calibre normal. Placa ateromatosa calcificada en el tronco braquiocefálico. Linfonodos mediastínicos de tamaño normal. Esqueleto torácico sin lesión traumática ni destructiva.

Impresión:
Examen sin evidencias de diseminación torácica. Ateromatosis del tronco braquiocefálico.